Informe de TC de tórax
Descripción de hallazgos: Vía aérea principal permeable. No se identifican nódulos sospechosos. Pequeña imagen nodular de forma poligonal mal delimitada en segmento anterior del LSD, inespecífica, podría corresponder a linfonodo intrapulmonar. Pequeños nódulos calcificados menores de 3 mm, de predominio en LID sin significado patológico. Algunas atelectasias subsegmentarias en lóbulo medio, língula y LII. Quiste del espacio aéreo aislado en la língula. No se identifica derrame pleural ni neumotórax. Corazón de tamaño normal. No se identifica derrame pericárdico. Grandes vasos mediastínicos de trayecto y calibre normales. Ateromatosis aórtica parcialmente calcificadas. No se observan linfonodos mediastínicos aumentados de tamaño. No se identifica lesiones óseas traumáticas ni destructivas.
Impresión: Pequeña imagen nodular poligonal en el LSD, inespecífica.